INFORME DE TC DE TÓRAX
HALLAZGOS: Se logra adecuada opacificación de la arteria pulmonar y sus ramas, no identificando defectos de llene compatibles con trombo. El tronco de la arteria pulmonar mide 26 mm. La relación ventrículo derecho-ventrículo izquierdo es menor a uno. Corazón de tamaño normal. Aorta es de calibre y trayecto normal. Arbol traqueobronquial permeable. Àreas en vidrio esmirilado y focos de condensación parcheados distribuidos en forma difusa con predominio en los segmentos dependientes, asociado a nódulos centrolobulillares con configuración en árbol en brote. No se identifica derrame pleural ni neumotórax. No se identifica linfonodos mediastínicos aumentados de tamaño.
IMPRESIÓN DIAGNÓSTICA: Examen negativo para tromboembolismo pulmonar. Focos de condensación parcheados asociado a signos de diseminación endobronquial, probablemente en contexto inflamatorio-infeccioso. Aspirativo? Se sugiere control